Informe de TC de tórax
Hallazgos: Árbol traqueo-bronquial principal permeable. Múltiples nódulos centrolobulillares y patrón de árbol en brote con engrosamiento de las paredes bronquiales e impactación mucosa que compromete segmento posterior del LSD y segmentos basales del LID. Nódulo de 8,3 mm en segmento apical del LSD(imagen 45), otro de 4,6 mm en LM ( imagen 48) y subpleural de 8,7 mm (imagen 47). Nódulo de 4 mm en el LSI (imagen 78). Atelectasia parcial del LII. Superficies pleurales sin alteraciones. Corazón de tamaño normal. Leve derrame pericardico. Grandes vasos mediastínicos de trayecto y calibre normales. Estenosis por compresión extrínseca de tronco venoso derecho. Ateromatosis aortica. Conglomerados de adenopatías mediastinicas prevasculares, paratraqueales y subcarinales, algunas calcificadas, que miden hasta 28 mm. Adenopatías hiliares bilaterales de hasta 31 mm. , supraclaviculares bilaterales de hasta 18 mm. Múltiples adenopatías axilares derechas, la de mayor tamaño mide 26 mm. Esqueleto torácico sin lesiones traumáticas ni infiltrativas evidentes. En imágenes de abdomen superior se observan múltiples adenopatías de predominio retroperitoneal ya conocidas.
Impresión: Conglomerados de adenopatías medistinicas, hiliares, supraclaviculares y axilares derechas, concordante con cuadro linfoproliferativo. Opacidades pulmonares en árbol en brote, que puede representar bronquiolitis o compromiso pulmonar por su enfermedad de base. Nódulos pulmonares indeterminados. Atelectasia parcial del LII. Leve derrame pericárdico.